TC DE TÓRAX

DESCRIPCIÓN DE HALLAZGOS:
Examen limitado por artefacto de movimiento respiratorio, y adquisición en espiración. Árbol traqueo bronquial principal permeable. Pulmones adecuadamente insuflados, sin imágenes de condensación. Bandas parenquimatosas densas asociadas a fenómenos de retracción del parénquima adyacente en ambos lóbulos superiores de aspecto cicatricial. No se observan nódulos sospechosos. Nódulo calcificado de 5 mm de la língula. Corazón de tamaño aumentado. No se observa derrame pericárdico. Grandes vasos mediastínicos de trayecto y calibre normales. Ateromatosis aortica y de arterias coronarias. No se observa adenopatias. Esqueleto torácico sin lesiones traumáticas ni infiltrativas.

IMPRESIÓN DIAGNÓSTICA:
Examen sin signos de diseminación intratorácica. Cardiomegalia. Cicatriz parenquimatosa del lóbulo superior izquierdo. Ateromatosis aortocoronaria.